TC de tórax

Descripción de hallazgos:
Árbol traqueo-bronquial principal permeable. No se observa imágenes de condensación. Nódulos sólidos bilaterales de distribución aleatoria, de mayor tamaño respecto a estudio previo. El nódulo de mayor tamaño, ubicado en el segmento apicoposterior el lóbulo superior izquierdo mide 22 mm (previamente medía 17 mm, imagen 128). Han aparecido una opacidad pulmonar alargada de 47 mm también el segmento apicoposterior de lóbulo superior izquierdo, adyacente al nódulo antes mencionado y otros pequeños nódulos sólidos pulmonares (Imágenes 46, 62, 113, 172, 173). No se observa derrame pleural ni pericárdico. Corazón de tamaño normal. Grandes vasos mediastínicos de trayecto y calibre normales. No se observa linfonodos mediastínicos mayores de 10 mm. Esqueleto torácico sin lesiones traumáticas ni destructivas. Reservorio de quimioterapia en región pectoral derecha con catéter con extremo distal insinuado en aurícula derecha.

Impresión:
Nódulos pulmonares bilaterales, de mayor tamaño y número respecto a estudio previo.